INFORME DE TC DE TÓRAX

HALLAZGOS:
Árbol tráqueo-bronquial principal permeable. Focos de condensación confluentes en los segmentos basales del lóbulo inferior derecho. El nódulo calcificado de 2 mm en el segmento ápico-posterior del lóbulo superior izquierda, benigno. No se observan nódulos sospechosos. Atelectasia subsegmentaria en el segmento inferior de la língula. Superficies pleurales y pericardio sin alteraciones. No se observa derrame pleural ni neumotórax. Corazón de tamaño normal. Grandes vasos mediastínicos de trayecto y calibre normales. Adenopatía paratraqueal inferior derecha de 11 mm.

IMPRESIÓN:
Neumonía basal derecha.